Descripción de hallazgos:
Árbol traqueo-bronquial principal permeable. Pulmones adecuadamente insuflados, sin imágenes de condensación. Tres nódulos en lóbulo medio, el mayor de 7 mm (imagen 156) y otro en língula de 6 mm (imagen 157). Nódulos en segmentos superiores de los lóbulos inferiores, a derecha mide 4 mm (imagen 139) y a izquierda 6 mm (imagen 149) Superficies pleurales y pericardio sin alteraciones. Corazón de tamaño normal. Grandes vasos mediastínicos de trayecto y calibre normales. Adenopatías mediastínicas de hasta 14 mm e hilares izquierdas de 16 mm. Esqueleto torácico sin lesiones. Engrosamiento parietal de aspecto neoplásico del esófago cervical ya descrita en informe de TC de cuello. Colelitiasis.

Impresión diagnóstica:
Engrosamiento de aspecto neoplásico del esófago cervical. Nódulos pulmonares bilaterales, sugerentes de implantes secundarios. Adenopatías mediastínicas e hilares izquierdas.